HALLAZGOS: Árbol traqueo-bronquial principal permeable. Pulmones adecuadamente insuflados, con múltiples nódulos sólidos bilaterales de hasta 25mm. asociados a pequeños nódulos centrolobulillares y engrosamiento septal peribroncovascular de tipo nodular, que sigue notoriamente el trayecto de los vasos periféricos, sugerente de metástasis endovasculares. Enfisema paraseptal y centrolobulillar bilateral, de predominio apical. Numerosas masas de adenopatías confluentes de hasta 49mm en mediastino y ambos hilios pulmonares. Pericardio sin alteraciones. Corazón de tamaño normal. Grandes vasos mediastínicos de trayecto y calibre normales. El tronco de la arteria pulmonar mide 26mm. Compromiso multisegmentario de cuerpos vertebrales desde T3 hacia caudal, y en arco posterior de 9ª costilla izquierda, por lesiones osteolíticas, con componentes de partes blandas, de aspecto agresivo.
IMPRESIÓN DIAGNÓSTICA: Estudio de etapificación de Tu. renal con signos de compromiso pulmonar, mediastínico y vertebral secundario.